Hallazgos: Tráquea y bronquios principales permeables. Pulmones poco insuflados, con fenómenos atelectásicos en la base pulmonar derecha. No se identifica nódulos pulmonares sospechosos. Estómago ascendido en hemitórax póstero-lateral derecho, sin proliferación en torno a él. Vía venosa conectada a un reservorio subcutáneo en pared torácica superior izquierda, cuyo extremo distal se encuentra en el tronco venoso izquierdo. No observo adenopatías mediastínicas. Corazón y grandes vasos de calibre y trayecto conservados. No hay derrame pleural ni pericárdico. No observo lesiones sospechosas.
Impresión: Sin evidencia de diseminación torácica actual.